Tomografía computada de tórax

Hallazgos:
El origen de las arterias coronarias es normal. El score de calcio coronario es de 36,8 UA. Las calcificaciones se identifican en las arterias descendente anterior y circunfleja. Corazón de tamaño normal. No se observa derrame pericárdico. Aorta y arteria pulmonar de calibre normal. No se observan focos de condensación ni nódulos sospechosos. Adenopatía paracardíaca derecha de 9 mm.

Impresión diagnóstica:
Score de calcio coronario de 36,8 UA, entre los percentiles 76 y 90 para la edad. Adenopatía paracardíaca derecha.